TC DE TÓRAX

ANTECEDENTES:
Neumonía bilateral.

HALLAZGOS:
Tráquea y bronquios principales permeables. Pulmones parcialmente insuflados, presentan patrón micronodular difuso de distribución perilinfática con predominio en lóbulos superiores, se asocia engrosamiento liso de los septos interlobulillares, de predominio basal. Múltiples focos de consolidación mal delimitados parcheados en ambos campos, y consolidación lobar del lóbulo medio. Derrame pleural bilateral de leve cuantía. Corazón aumentado de tamaño, calcificaciones coronarias. Tronco de arteria pulmonar dilatado hasta 42 mm. Adenopatías parcialmente calcificadas en ubicación paratraqueal y subcarinal además de los hilios pulmonares. Derrame pericárdico de leve cuantía.

IMPRESIÓN DIAGNÓSTICA:
Relleno alveolar multifocal concordante con antecedente de neumonía. Alteración pulmonar difusa de patrón micronodular, en el diagnóstico diferencial a considerar neumoconiosis, sarcoidosis. Signos de edema pulmonar intersticial, cardiomegalia, cardiopatía coronaria. Signos de hipertensión pulmonar.